TC de tórax

Descripción de hallazgos:
Árbol traqueo-bronquial principal permeable. No se identifican imágenes de condensación ni nódulos mayores a 4 mm. Como variante anatómica se identifica cisura accesoria de la vena acigos. Pleura y pericardio sin alteraciones. Corazón de tamaño conservado. Grandes vasos mediastínicos de trayecto y calibre conservado. El tronco de la arteria pulmonar mide 22 mm y la aorta ascendente mide 28 mm. No se identifican linfonodos mediastínicos mayores a 10 mm. Reservorio de quimioterapia de ubicación subpectoral izquierda con su extremo distal a nivel del tronco venoso braquiocefálico izquierdo.

Impresión:
Examen sin evidencias de diseminación en el tórax de su enfermedad.